TC de tórax

Hallazgos:
Árbol traqueo-bronquial principal permeable. Atelectasia basal derecha. No se identifican focos condensación ni nódulos sospechosos. Persisten en ambos campos pulmonares las áreas de retículo intralobulillar subpleural, con gradiente ápico-basal y escasas bronquiolectasias por tracción, No se identifica zonas de panalización. Moderado derrame pleural derecho y laminar a izquierda. Corazón de tamaño normal. No se observa derrame pericárdico. Grandes vasos mediastínicos de trayecto y calibre normales. Placas ateromatosas calcificadas aórticas. Linfonodos mediastínicos de tamaño normal. Acuñamiento del cuerpo vertebral de D11, no presente en estudio previo. Várices esofágicas.

Impresión diagnóstica:
Estabilidad de la enfermedad pulmonar intersticial difusa con elementos de fibrosis. Derrame pleural bilateral, moderado a derecha. Fractura por insuficiencia del cuerpo vertebral de D11. Resto del estudio sin cambios significativos.